TOMOGRAFÍA COMPUTADA DE TÓRAX
HALLAZGOS: Árbol tráqueo-bronquial principal permeable. Grandes vasos mediastínicos de trayecto y calibre normal. Persisten de similar tamaño nódulos pulmonares descritos en exámenes previos. No se observa derrame pleural. No se observa linfonodos mediastínicos aumentados de tamaño. Corazón de tamaño normal. Calcificaciones parietales de aorta descendente y de arteria coronaria. Ascenso diafragmático derecho.
IMPRESIÓN: Pequeños nódulos pulmonares sin variación con respecto a tomografía previa. Ascenso diafragmático derecho, posiblemente por parálisis frenica.